TC de tórax
Descripción de hallazgos: Adecuado contraste de la arteria pulmonar y sus ramas, no se observaron trombos. Tronco de la arteria pulmonar aumentado de calibre, mide 34 mm. Corazón de tamaño normal, no se observa derrame pericárdico. Aorta permeable y de calibre normal. Tiroides aumentada de tamaño, con nódulos bilaterales y una gruesa calcificación en el lóbulo izquierdo. Adenopatía del ligamento pulmonar izquierdo de 11 mm en el eje menor y un linfonodo axilar izquierdo de 16 mm en el eje mayor. Derrame pleural bilateral moderado, mayor a izquierda, sin signos de loculación. Atelectasia completa de los lóbulos inferiores y parcial de la língula. Vía aérea principal permeable. No se observa focos de condensación. Pequeños quistes de pared fina en lóbulos superiores y lóbulo medio, uno del segmento anterior del lóbulo superior derecho de leve mayor tamaño, el resto estables. Catéter yugular derecho con extremo distal en vena cava superior. Sin lesiones óseas de aspecto agresivo.
Impresión: Sin evidencia de tromboembolismo pulmonar. Moderado derrame pleural bilateral, mayor a izquierda. Dilatación de la arteria pulmonar. Bocio nodular. Adenopatías mediastínica inferior izquierda y axilar izquierda, inespecíficas.